Descripción de hallazgos:
Árbol traqueo-bronquial principal permeable. Pulmones adecuadamente insuflados, sin imágenes de condensación ni nódulos sospechosos. Pequeños nódulos pulmonares calcificados, benignos. Fino retículo subpleural en la porción declive del lóbulo inferior derecho, que puede estar en contexto de hipoventilación. No se identifica derrame pleural. Corazón de tamaño normal. Pericardio sin alteraciones. Ateromatosis coronaria. Grandes vasos mediastínicos de trayecto y calibre normales. Ateromatosis aórtica. No se observa linfonodos mediastínicos aumentados de tamaño. Esqueleto torácico sin lesiones traumáticas evidentes. Aumento difuso de la densidad ósea compatible con enfermedad renal crónica. Catéter doble lumen yugular derecho, con extremo distal en vena cava superior. Reservorio pectoral izquierdo con extremo distal en tronco venoso braquicefálico izquierdo. Pequeño nódulo hipodenso de 4 mm en el lóbulo tiroideo izquierdo.

Impresión diagnóstica:
Ateromatosis aorto-coronaria.